TC DE TÓRAX
HALLAZGOS: El árbol traqueo bronquial principal se observa permeable. En el lóbulo superior derecho se identifica dos pequeños nódulos no mayores de 2 a 3 mm. de diámetro. En ambos lóbulos inferiores se observa bandas atelectásicas subsegmentarias. Las estructuras vasculares mediastínicas no presentan alteraciones, salvo algunas placas calcificadas en las paredes aórticas. No se observa linfonodos mediastínicos aumentados de tamaño. No se observa derrame pleural.
IMPRESIÓN: Pequeños nódulos pulmonares de naturaleza indeterminada.